Tomografía computada de tórax
Descripción de hallazgos: Vía aérea principal permeable. Engrosamiento difuso de las paredes bronquiales. No se observa focos de condensación. Moderado enfisema pulmonar paraseptal y centroacinar. Opacidades reticulares y en vidrio esmerilado pulmonares bilaterales de predominio periférico y basal, sin panalización. No se observa nódulos pulmonares ni derrame pleural. Grandes vasos mediastínicos permeables y de calibre normal. Calcificaciones parietales aórticas y en el origen de los troncos supraaórticos. Corazón de tamaño normal. No se observa derrame pericárdico. Linfonodos de 11 mm subcarinal y en el hilio izquierdo. Esqueleto torácico sin lesiones infiltrativas. Leve acuñamiento anterior de cuerpos vertebrales T11 y T12.
Impresión: Pequeñas adenopatías subcarinal e hiliar izquierda, inespecíficas. Enfisema pulmonar y signos de enfermedad pulmonar difusa. Ateromatosis aórtica.